Tomografía computada de tórax
Hallazgos: Tráquea y bronquios principales permeables. Extenso enfisema paraseptal y centrolobulillar bilateral, de predominio en lóbulos superiores, asociado a la presencia de bulas apicales que miden hasta 9 cm a izquierda. No se observa focos de condensación. Atelectasias subsegmentarias del lóbulo medio y lóbulo inferior izquierdo. Superficies pleurales lisas. Corazón de tamaño normal. Pericardio sin alteraciones. Grandes vasos mediastínicos de calibre conservado. El tronco de la arteria pulmonar mide 25 mm. Masa sólida parcialmente calcificada, ubicada en la región subcarinal y en estrecho contacto con el esófago, que mide aproximadamente 51 x 19 x 46 mm, de límites poco definidos, sin alteraciones del tejido circundante No se visualizan lesiones óseas destructivas. Fracturas costales izquierdas antiguas. Pequeña hernia hiatal por deslizamiento y hernias diafragmáticas posteriores con contenido adiposo.
Impresión diagnóstica: Enfisema pulmonar, asociado a bulas apicales. Masa de mediastino hacia posterior de aspecto no agresivo que impresiona depender de la pared del esófago.